Tomografía computada de tórax

Hallazgos:
Árbol tráqueo-bronquial principal permeable y de calibre conservado. Pulmones regularmente insuflados, sin imágenes de condensación ni nódulos. Bandas atelectásicas bibasales. No se observa derrame pleural. No se observa linfonodos mediastínicos aumentados de tamaño. Grandes vasos mediastínicos de trayecto y calibre normal. Calcificaciones parietales aisladas en el arco aórtico. No se identifican signos de trombosis pulmonar hasta las ramas subsegmentarias visibles. Corazón de tamaño normal.

Impresión diagnóstica:
Examen sin signos de diseminación torácica.